Descripción de hallazgos: Tráquea y bronquios fuentes permeables. Cambios postquirúrgicos de lobectomía inferior derecha. No se observa nódulos pulmonares sospechosos. Persiste pequeña opacidad subpleural de 3 mm en el lóbulo superior izquierdo, de aspecto no agresivo y sin cambios. Grandes vasos mediastínicos permeables y de calibre conservado. Corazón de tamaño normal, no se observa derrame pericárdico. Reservorio de quimioterapia en hemitórax izquierdo con extremo distal de catéter en vena cava superior. No se identifica adenopatías mediastínicas, hiliares o axilares. Esqueleto torácico sin lesiones de aspecto agresivo.
Impresión diagnóstica: Sin evidencias de recidiva torácica.